Tomografía computada de tórax
Hallazgos: Árbol traqueo-bronquial principal permeable. Se observan múltiples focos parcheados de condensación de distribución peribroncovascular y subpleurales, de predominio basal, algunos de ellos marginados por un tenue halo en vidrio esmerilado. No se observa derrame pleural, tampoco neumotórax. Corazón de tamaño normal. No se observa derrame pericárdico. Grandes vasos mediastínicos de trayecto y diámetro normales. No se observan linfonodos mediastínicos aumentados de tamaño. Nefrolitiasis derecha.
Impresión: Múltiples focos de relleno alveolar, de aspecto inflamatorio-infeccioso.Considerar en los diagnósticos diferenciales, etiología fúngica.